Hallazgos: Al comparar con estudio anterior ha disminuido significativamente la opacidades en vidrio esmerilado centrolobulillar que se observa en el estudio anterior. Actualmente se definió un foco de vidrio esmerilado y relleno alveolar en el segmento basal posterior del lóbulo inferior izquierdo y un nódulo con pequeña cavitación central en el segmento apicoposterior del lóbulo superior izquierdo , de 7 mm de diámetro. No se observa derrame pleural. Corazón y grandes vasos sin cambios. Linfonodos hiliares y mediastínicos de tamaño normal.